Hallazgos:
Examen técnicamente adecuado, con buena opacificación de la arteria pulmonar y sus ramas. No se observan defectos de llene en el árbol arterial pulmonar que sugieran trombos. Tronco de la arteria pulmonar de calibre normal, mide 29 mm de diámetro. Cámaras cardiacas aumentadas globalmente de tamaño, con predominio a derecha, con relación VD/VI mayor de 1. Prótesis valvular mitral. Reflujo de contraste hacia venas hepáticas. Marcapaso en región pectoral izquierda. Electrodo de marcapaso con extremo en ventrículo derecho. Aorta torácica de trayecto y calibre conservado, con placas de ateroma distribuidas principalmente en el cayado. No se observan linfonodos mediastínicos aumentados de tamaño. Superficies pleurales y pericardio sin alteraciones. Árbol traqueo-bronquial principal permeable. Pulmones sin imágenes de condensación ni nódulos sospechosos. Esqueleto torácico sin lesiones traumáticas ni infiltrativas evidentes.

Impresión:
Examen sin evidencias de tromboembolismo pulmonar. Cardiomegalia de predominio derecho. Sin evidencias de masas intracardiacas. Ateromatosis aórtica.